DESCRIPCIÓN DE HALLAZGOS:
Árbol traqueo-bronquial principal permeable. Pulmones adecuadamente insuflados, sin imágenes de condensación. Atelectasias subsegmentarias en el segmento anterior del lóbulo superior derecho y en la língula. Superficies pleurales y pericardio sin alteraciones. Corazón de tamaño normal. Ateromatosis de arterias coronarias. Grandes vasos mediastínicos de trayecto y calibre normales. No se observan linfonodos mediastínicos aumentados de tamaño. Secuelas de fracturas del sexto, séptimo y noveno arco costal posterior derecho. Fractura desplazada del octavo arco costal posterior derecho. Cambios degenerativos de la columna dorsal. Suturas de esternotomia media.

IMPRESIÓN:
Atelectasias subsegmentarias en el segmento anterior del lóbulo superior derecho y en la língula. Fractura desplazada del octavo arco costal posterior derecho y fracturas antiguas de sexto, séptimo y noveno arco costal ipsilateral. Ateromatosis de arterias coronarias.